TC de tórax

Hallazgos:
Árbol tráqueo-bronquial principal permeable. Grandes vasos mediastínicos de trayecto y calibre normal. Pulmones bien insuflados. Se observan los siguiente nódulos: Nódulo de LSD mide 4 mm (antes 7mm). Nódulo seg apicoposterior del LSI mide 3mm (antes 3mm). Nódulo seg. apicoposterior del LSI mide 2 mm (antes 3mm). Nódulo del segmento superior del LII que media 6mm, ya no es visible. Nódulo del seg. basal ant. del LII mide 3 mm (antes 5mm). Nódulo del seg basal ant. Del LID mide 8 mm (antes 6mm). Se observan pequeños nódulos menores de 2 mm en segmento basal posterior del LID, sin cambios. No se observa derrame pleural. Adenopatías hiliar derecha y mediastínicas de mayor tamaño que en examen previo. En particular adenopatia subcarinal mide 25 mm (antes 19mm). Corazón de tamaño normal.

Impresión:
Aumento de tamaño de adenopatías mediastínicas e hiliar derecha. Aumento de tamaño de pequeño nódulo pulmonar del seg. basal anterior del LID. El resto de los nódulos ha disminuido, mantenido o desaparecido.